TOMOGRAFÍA COMPUTADA DE TÓRAX
DESCRIPCIÓN DE HALLAZGOS: Traqueo-bronquial principal. Engrosamiento bronquial difuso. Numerosos pequeños focos de impactación mucosa de predominio distal y en lóbulos inferiores. No se observan imágenes de condensación. Algunas opacidades centrolobulillares periféricas y en vidrio esmerilado aisladas en segmentos superiores de ambos lóbulos inferiores, posiblemente en contexto de hábito tabáquico. Pequeños nódulos pulmonares, la mayoría subpleurales y todos menores de 5 mm. Los de mayor tamaño en lóbulo superior derecho de 3 y 5 mm (imagen 101 e imagen 94) y en el pulmón derecho de hasta 3 mm, por ejemplo en el segmento superior del lóbulo inferior derecho (imagen 153). Algunos nódulos calcificados, benignos. Bandas atelectásicas retractiles en el lóbulo superior derecho y algunas en lóbulo medio, de aspecto cicatricial. También se identifican finas líneas atelectásica bilaterales. Pericardio sin alteraciones. No se observa derrame pleural. Grandes vasos mediastínicos de calibre y trayecto conservados. Pequeñas placas calcificadas en arco de la aorta. Corazón de tamaño normal. Calcificaciones en vasos coronarios izquierdos. No se observan adenopatías mediastínicas aumentadas de tamaño. Esqueleto torácico sin lesiones infiltrativas ni destructivas evidentes. Hernia hiatal por deslizamiento.
IMPRESIÓN: Nódulos pulmonares de naturaleza indeterminada. Bandas atelectásicas cicatriciales en lóbulo superior derecho. Ateromatosis aortocoronaria. Hernia hiatal.